Tomografía computada de tórax
Hallazgos: Árbol traqueo-bronquial principal permeable. Bandas atelectásicas en segmentos basales de lóbulos inferiores, mayor a izquierda, asociado ascenso del hemidiafragma izquierdo. Tenues áreas de atenuación en mosaico en lóbulo inferior derecho. Nódulo de 3 mm en el segmento ápico-posterior del LSI (imagen 34). Nódulo de 2 mm en el segmento apical del lóbulo superior derecho (imagen 36). Nódulo de 3 mm en el segmento posterior del LSD (imagen 50). Nódulo de 2 mm en el segmento posterior del LSD (imagen 72). Superficies pleurales y pericardio sin alteraciones. Corazón de tamaño normal. Ateromatosis aórtica. Tronco de la arteria pulmonar de 35 mm. Resto de los grandes vasos mediastínicos de trayecto y calibre normales. No se observan linfonodos mediastínicos aumentados de tamaño. Nódulo de 20 mm en el lóbulo tiroídeo izquierdo. Esqueleto torácico sin lesiones traumáticas ni infiltrativas evidentes.
Impresión: Pequeños nódulos pulmonares de naturaleza indeterminada. Ateromatosis aórtica. Dilatación del tronco de la arteria pulmonar como hallazgo sugerente de hipertensión pulmonar. Nódulo tiroídeo izquierdo.